Hallazgos:
Vía aérea central permeable. Derrame pleural izquierdo de leve a moderada cuantía, asociado a atelectasia pasiva del parénquima pulmonar adyacente. En el cojinete adiposo epipericardico izquierdo destaca una área focal de 26 mm, marginada por un halo de mayor densidad. Tenue opacidad en vidrio esmerilado en el parenquima pulmonar vecino. Corazón de tamaño normal. Grandes vasos mediastínicos de trayecto y calibre conservados. No se observa linfonodos mediastínicos mayores de 10 mm. No se observa alteraciones en los cuerpos vertebrales ni de huesos costales.

Impresión:
Hallazgos sugerentes de necrosis grasa pericárdica, asociado a leve derrame pleural izquierdo.